Informe de TC de tórax

Hallazgos:
Árbol traqueo-bronquial principal permeable. Ha desaparecido el nódulo de 4 mm del segmento lateral del lóbulo medio visible en tomografía computada previa. El nódulo subpleural de 2 mm en este segmento no presenta cambios (imagen 140), sin cambios. Escasas imágenes de enfisema paraseptal en lóbulos superiores sin cambios. Persisten las opacidades en lóbulo medio y lóbulo superior sugerentes de cambios post actínicos. Superficies pleurales y pericardio sin alteraciones. Corazón de tamaño normal. Grandes vasos mediastínicos de trayecto y calibre normales. No se observan linfonodos mediastínicos aumentados de tamaño. Esqueleto torácico sin lesiones.

Impresión diagnóstica:
Nódulo en lóbulo medio sin cambios. Cambios post actínicos en LM y LSD